TC de tórax

Hallazgos:
Árbol traqueo-bronquial principal permeable. No se observa foco de condensación. El nódulo de 5 mm del segmento apical de lóbulo superior derecho descrito en examen previo

Impresión:
Pequeño nódulo de 3 mm en el segmento posterior del lóbulo superior derecho (imagen 117), sin cambios. No han aparecido otros nódulos. Superficies pleurales y pericardio sin alteraciones. Corazón de tamaño normal. Grandes vasos mediastínicos de trayecto y calibre conservados. No se observa linfonodos mediastínicos aumentados de tamaño. Persisten algunos linfonodos axilares izquierdos de hasta 10 mm en el eje mayor, inespecíficos, sin cambios. Escaso tejido tímico en mediastino anterior. Esqueleto torácico sin lesiones traumáticas ni destructivas. Reservorio de quimioterapia en región pectoral derecha con catéter con extremo distal en vena cava superior. Pequeñas hernias diafragmáticas posteriores con contenido adiposo.